Informe de TC de tórax

Hallazgos:
Tráquea y bronquios principales permeables. Tubo endotraqueal con extremo distal a 42 mm de la carina. Se han resuelto los signos de congestión pulmonar. No se observa focos de condensación. Atelectasias de los segmentos basal posterior y basal lateral en ambos lóbulos inferiores. Leve derrame pleural bilateral. Corazón de tamaño normal, no se observa derrame pericárdico. Calcificaciones en arterias coronarias. Grandes vasos mediastínicos de trayecto y calibre normales. Ateromatosis aórtica y de vasos supraaórticos. No se observa linfonodos mediastínicos mayores de 10 mm. Catéter venoso central yugular derecho con extremo distal en unión cavo atrial. Sonda enteral de trayecto esofágico con extremo distal en el estómago.

Impresión:
Resolución de los signos de congestión pulmonar. Leve derrame pleural bilateral. Ateromatosis aortocoronaria.